HALLAZGOS:
Artefactos de movimiento. Examen con buena opacificación de la arteria pulmonar y sus ramas. No se observan defectos de llene en el árbol arterial pulmonar compatibles con trombos. Tronco de la arteria pulmonar de 30 mm de diámetro. Cámaras cardiacas de tamaño conservado, con relación VD/VI < 1. Pericardio sin alteraciones. Grandes vasos mediastínicos sin alteraciones. No se observan linfonodos mediastínicos aumentados de tamaño. Árbol traqueo-bronquial principal permeable. Nodulos pulmonares bilaterales de hasta 20 mm. En la base pulmonar derecha se identifican opacidades reticulares finas de predominio periférico y basal con areas de panalizacion. Derrame pleural izquierdo leve. Esqueleto torácico sin lesiones traumáticas ni infiltrativas evidentes. En cortes de abodmen superior se observan adenopatías retroperitoneales de hasta 14 mm e hígado de contornos irregulares y areas hipodensas mal definidas en el lóbulo hepático derecho.

IMPRESIÓN:
Examen sin evidencias de tromboembolismo pulmonar. Nodulos pulmonares bilaterales compatibles con implantes secundarios. Dilatacion del tronco de la arteria pulmonar. Signos de enfermedad pulmonar difusa con elementos de fibrosis del tipo UIP. Adenopatias retroperitoneales.